TC de tórax
Descripción de hallazgos: Adecuada opacificación de arteria pulmonar y ramas pulmonares, sin defectos de llene sugerentes de trombos. Arteria pulmonar de calibre conservado. Relación ventrículo derecho/ ventrículo izquierdo menor a uno. Árbol tráqueo-bronquial principal permeable. Grandes vasos mediastínicos de trayecto y calibre normal. Pulmones bien insuflados, sin sombras de condensación ni nódulos. No se observa derrame pleural ni derrame pericardico. No se observa linfonodos mediastínicos aumentados de tamaño. Corazón de tamaño normal.
Impresión diagnóstica: Examen negativo para TEP.